TOMOGRAFÍA COMPUTADA DE TÓRAX

DESCRIPCIÓN DE HALLAZGOS:
Árbol traqueobronquial principal permeable con algunas secreciones endotraqueales. Derrame pleural bilateral de moderada cuantía, mayor a izquierda, con bordes irregulares y contornos convexos asociado a atelectasia bibasal. Engrosamiento septal en lóbulos inferiores. Nódulo en la cisura menor de 5 mm, de contornos poligonales, sugerente de linfonodo. Pequeña imagen quística de 10 mm en el lóbulo medio, inespecífica. Corazón de tamaño normal. Mínimo derrame pericárdico. Grandes vasos mediastínicos de trayecto y calibre normales. Defecto de llene central de la vena yugular interna derecha que se extiende hasta segmento craneal de la vena cava superior, compatible con trombosis. Ateromatosis coronaria. No se observan linfonodos mediastínicos aumentados de tamaño. Linfonodo hiliar derecho de 8 mm. Esqueleto torácico sin lesiones destructivas. Secuelas de fracturas costales bilaterales. Nódulo con densidad de tejido adiposo de 22 mm en la periferia del músculo subescapular derecho, posiblemente lipoma.

IMPRESIÓN:
Derrame pleural bilateral, mayor a izquierda, con algunos signos de loculación. Atelectasias bibasales. Trombosis parcial de la vena yugular interna derecha con extensión a vena cava superior.